Hallazgos:
Vía aérea principal permeable. Bandas parenquimatosas retráctiles en el lóbulo superior derecho y, en menor medida, en el segmento superior del lóbulo inferior derecho, asociadas a bronquiectasias cilíndricas, compatible con cambios post actínicos. No se observa focos de condensación. Nódulo pulmonar sólido de 4 mm en el segmento medial del lóbulo medio (imagen 52), otro nódulo sólido en el mismo segmento de 7 mm (imagen 85) y nódulo sólido de 10 mm en el segmento basal posterior del lóbulo inferior derecho (imagen 111). Pequeño nódulo de 2 mm en el segmento apicoposterior del lóbulo superior izquierdo (imagen 35). No se observa derrame pleural. Grandes vasos mediastínicos de calibre normal. Calcificaciones parietales aórticas y en troncos supraaórticos, en la aorta las calcificaciones comprometen la raíz, el arco y aorta descendente, sin placas significativas en la aorta ascendente tubular. Corazón de tamaño normal. Extensas calcificaciones en arterias coronarias. No se observa derrame pericárdico. No se observa adenopatías. Nódulo tiroideo derecho calcificado de 14 mm. No se observa lesiones óseas destructivas. Pequeño foco esclerótico en el noveno arco costal izquierdo, inespecífico, posiblemente corresponda a foco de enostosis. Leve disminución de altura cuerpos vertebrales dorsales inferiores. Calcificaciones mamarias bilaterales y cambios de aspecto postratamiento en región mamaria derecha. Nódulos hipodensos renales derechos de aspecto quístico, el mayor de 64 mm.

Impresión:
Nódulos pulmonares bilaterales de naturaleza indeterminada. Cambios post actínicos pulmonares derechos. Ateromatosis aortocoronaria. Nódulo tiroideo derecho.